Tomografía computada de tórax
Descripción de hallazgos: Leve artefacto de movimiento. Adecuado contraste de arteria pulmonar y ramas segmentarias. Defectos de llene centrales sugerentes de trombos en rama interlobar derecha y ramas para los segmentos anterior del lóbulo superior derecho, lateral del lóbulo medio y segmentos basales de los lóbulos inferiores. Arteria pulmonar mide 22 mm a nivel del tronco. Cámaras cardiacas de tamaño normal, sin desviación de septo y con relación VD/VI menor a 1. Aorta de calibre normal. Linfonodos mediastínicos de tamaño normal. Linfonodo hiliar izquierdo de 9 mm. Árbol tráqueo-bronquial principal permeable. No se observa imágenes de condensación. Tres nódulos pulmonares menores de 4 mm en los segmentos anteriores de los lóbulos superiores y lateral del lóbulo medio. Opacidad nodular alargada de 6 mm paracisural derecha. No se observa derrame pleural ni neumotórax.
Impresión: Tromboembolismo pulmonar interlobar derecho y multisegmentario bilateral sin signos de sobrecarga ventricular derecha. Pequeños nódulos pulmonares bilaterales de naturaleza indeterminada.